Antecedentes clínicos:
Tos en estudio. Fundoplicatura

Hallazgos:
Tráquea y bronquios permeables, de calibre conservado. Escasas secreciones bronquiales. No se observan focos de condensación ni nódulos mayores de 4 mm. Superficies pleurales normales. Aorta torácica y arteria pulmonar de calibre conservado. Corazón de tamaño normal. No se observan adenopatías hiliares o mediastínicas. En el esófago distal se observa dilatación y contornos nodulares que se proyectan desde la pared hacia el lumen, que pueden corresponder a cambios quirúrgicos de fundoplicatura y una recidiva de la hernia. Se sugiere considerar evaluación dirigida. Estructura ósea sin lesiones destructivas.

Impresión:
Estudio pulmonar sin hallazgos significativos. Esófago distal distendido y con contornos nodulares en su interior, que si bien puede corresponder a cambios secundarios a cirugía (fundolicatura.) se sugiere considerar evaluación dirigida.